Hallazgos:
Tráquea y bronquios principales permeables. No se identifican imágenes de condensación ni nódulos pulmonares sospechosos. Opacidades lineales en el aspecto posterior de ambos lóbulos inferiores, de aspecto atelectásico. Grandes vasos mediastínicos de calibre trayecto conservados, sin alteraciones parietales significativas. Superficies pleurales y pericardio sin alteraciones. Corazón de tamaño normal. No se observan adenopatías mediastínicas. Esqueleto torácico sin lesiones destructivas evidentes.

Impresión:
Examen sin hallazgos patológicos.